TOMOGRAFÍA COMPUTADA DE TÓRAX
HALLAZGOS: Artefacto de movimiento e hipoinsuflación que limita el estudio. Masas sólidas - conglomerado de adenopatías de contornos lobulados que impresionan comprometer ambos hilios pulmonares y mediastino visceral. Estas lesiones hacia cefálico contactan ampliamente el lóbulo tiroideo izquierdo sin un plano categórico de clivaje, hacia el hilio derecho compromete y estenosa principalmente el bronquio lobar y sus ramas segmentarias para lóbulo superior derecho. Hacia el hilio izquierdo engloba y estenosa el bronquio fuente y sus ramas lobares, observando disminución del lumen para el lóbulo superior izquierdo, mientras que los bronquios para el lóbulo inferior izquierdo y língula no se visualizan, pudiendo estar completamente estenosados o comprometidos por la lesión. Imagen de condensación - atelectasia completa del lóbulo inferior izquierdo, donde no es posible evaluar la presencia de masas o nódulos metastásicos en este studio no contrastado. La lesión de mayor tamaño en mediastino visceral mide aproximadamente 86 x 73 mm en sus ejes axiales principales x hasta 63 mm de diámetro máximo cefalocaudal. Numerosos nódulos sólidos pulmonares derechos, los de mayor tamaño son satélites a la lesión hiliar derecha y miden hasta 24 mm. También se observan algunos nódulos en otros lóbulos pulmonares, p.ej. uno de hasta 14 mm p.ej. en el lóbulo inferior derecho. En segmentos insuflados del campo pulmonar izquierdo no visualizo nódulos mayores de 6mm. Densidades reticulares de predominio subpleural y adyacentes a las cisuras, de predominio en base pulmonar derecha. Se asocian numerosas bronquiectasias y quistes subpleurales, estos últimos que pudieran ser de origen enfisematoso o menos probablemente por panalización. Base pulmonar izquierda no evaluable. Opacidades en vidrio esmerilado parcheadas hacia el aspecto posterior del lóbulo superior derecho y otros focos de mayor tamaño en el lóbulo medio y en el segmento anterior del lóbulo superior derecho. Corazón de tamaño conservado. Extensas calcificaciones coronarias. Stent en CD. Pericardio fino, sin derrame. Leve derrame pleural derecho y moderado izquierdo, con atelectasias subsegmentarias de la língula y del segmento apicoposterior del lóbulo superior izquierdo. Arteria pulmonar de 30 mm. Aorta torácica elongada y de calibre conservado, con calcificaciones moderadas en el arco y leves en aorta descendente. Adenopatías cervicales inferiores izquierdas de hasta 23 mm y múltiples adenopatías mediastínicas de hasta 29 mm , de localización prevascular, paratraqueal superior e inferior bilateral, subcarinales, subaórticas e hiliares bilaterales. Esqueleto torácico sin lesiones infiltrativas evidentes. Cambios degenerativos en columna dorsal, con fractura de la plataforma superior y acuñamiento anterior de un cuerpo vertebral dorsal medio.
IMPRESIÓN: Masas de aspecto neoplásico hiliar bilateral y en mediastino visceral, con compromiso estenosante traqueal e hiliar. Considerar dentro de las posibilidades una lesión primaria pulmonar. Nódulos sólidos pulmonares derechos y múltiples adenopatías mediastínicas e hiliares bilaterales de aspecto secundario. Signos de enfermedad pulmonar intersticial difusa con elementos de fibrosis y enfisema pulmonar. Focos en vidrio esmerilado en pulmón derecho de aspecto inflamatorio infeccioso, con patrón indeterminado para neumonía covid 19, por lo que éste y otros diagnósticos deben ser considerados. Derrame pleural bilateral, siendo hasta moderado a izquierda. Ateromatosis aórtica y coronaria. Bocio con extension intratorácica.